Informe de TC de tórax
Hallazgos: Árbol tráqueo-bronquial principal permeable. Grandes vasos mediastínicos de trayecto y calibre normal. Pulmones bien insuflados, sin sombras de condensación. Nódulo calcificado de 2 mm en el segmento superior del lobulo inferior izquierdo. No se observa derrame pleural. No se observa linfonodos mediastínicos aumentados de tamaño. Corazón de tamaño normal. Pequeña hernia diafragmática posterior bilateral, con contenido adiposo.
Impresión diagnóstica: Nódulo pulmonar calcificado de aspecto benigno. Pequeña hernia diafragmática posterior bilateral.